TC de tórax
Descripción de hallazgos: Menor calibre de vena yugular interna derecha, mide aproximadamente 5 mm de diámetro transverso en su porción medible. Venas yugular interna izquierda, subclavias, braquiocefálicas y cava superior permeables y de calibre normal. Dilatación sacular de 11 mm de la vena axilar derecha. Corazón con dilatación de las cámaras izquierdas y balonamiento apical del VI. Extensas calcificaciones coronarias. Aorta torácica permeable, con extensas placas de ateroma calcificadas y no calcificadas, varias de superficie ulcerada, así como en los troncos supraaórticos. Aneurisma sacular de la aorta ascendente distal hasta 43 mm y del arco aórtico proximal, la aorta a este nivel alcanza 28 mm. También hay dilatación de la aorta supradiafragmática, mide aproximadamente 32 mm. Troncos supraaórticos permeables. Tronco de la arteria pulmonar de calibre normal, sin trombos en sus ramas principales. No se observa derrame pericárdico. Derrame pleural laminar derecho. No se observaron adenopatías según criterio tamaño. Pequeños linfonodos axilares derechos, de morfología normal. Abundante desarrollo de circulación colateral arterial y venosa en la región axilar y pared torácica a derecha, con signos de edema del tejido adiposo subcutáneo. Vía aérea principal permeable. Pulmones hipoinsuflados. No se observa focos de condensación ni nódulos de carácter sospechoso. Catéter yugular derecho con extremo distal en aurícula derecha. No se observa lesiones óseas de carácter infiltrativo.
Impresión: Estenosis de vena yugular interna derecha. Ateromatosis aortocoronaria y de troncos supraaórticos, con aneurismas de aorta ascendente, arco y aorta descendente. Dilatación de cámaras cardíacas izquierdas. Derrame pleural laminar derecho. Colaterales arteriovenosas axilares y torácicas a derecha.